Hallazgos:
Examen técnicamente adecuado, con buena opacificación de la arteria pulmonar y sus ramas. No se observan defectos de llene en el árbol arterial pulmonar compatibles con trombos. Tronco de la arteria pulmonar de 23 mm de diámetro. Cámaras cardiacas de tamaño conservado, con relación VD/VI < 1. Grandes vasos mediastínicos de calibre y trayecto conservado. No se observan linfonodos mediastínicos aumentados de tamaño. Superficies pleurales y pericardio sin alteraciones. Árbol traqueo-bronquial principal permeable. Pequeño traqueocele posterolateral derecho, no complicado. Pulmones adecuadamente insuflados, sin imágenes de condensación ni nódulos sospechosos. Tenues nódulos en vidrio esmerilado segmento basal posterior, menores de 5 mm, inespecíficos. Pudieran ser de origen inflamatorio. Esqueleto torácico sin lesiones traumáticas ni infiltrativas evidentes. Nódulos hipodensos y calcificaciones gruesas en ambos lóbulos tiroideos.

Impresión diagnóstica:
Examen sin evidencias de tromboembolismo pulmonar. Nódulos tiroideos. Resto del estudio sin hallazgos patológicos significativos.